Tomografía computada de tórax

Descripción de hallazgos:
Cánula de traqueostomía con extremo distal de 32 mm la carina. Vía aérea central distal a la cánula, permeable y de calibre habitual. Comparativamente con examen previo han aumentado significativamente de las imágenes de condensación, observando actualmente extenso compromiso de ambos campos pulmonares, con sólo pequeñas áreas no afectadas por consolidación. Tronco de la arteria pulmonar dilatado, mide de 35 mm. Corazón aumentado de tamaño en forma global, con cambios postquirúrgicos de prótesis mecánica mitral y del plano anular tricúspideo. Aorta torácica de calibre normal, con algunas calcificaciones parietales. Adenopatía paratraqueal derecha 12 mm y otra subcarinal de 14 mm, posiblemente reactivas. Derrame pleural laminar bilateral. No se aprecia derrame pericárdico. Esqueleto torácico sin lesiones agresivas. Leve dehiscencia de la esternotomía, con cerclajes esternales continuos y no asociada a colecciones actuales. Material radio denso posterior al lóbulo tiroideo derecho que puede corresponder a clips quirúrgicos. Extensa circulación colateral venosa en relación a regiones axilar derecha y cervical y en menor cuantía en pared torácica posterior y anterior del tórax. Cambios edematosos de partes blandas de la pared torácica y región cervical.

Impresión:
Progresión significativa de la neumonía multifocal, predominando actualmente extensas imágenes de condensación en ambos campos pulmonares. Dilatación del tronco de la arteria pulmonar. Cardiomegalia, con cambios postquirúrgicos de prótesis mitral y tricuspídea. Derrame pleural bilateral laminar. Leve dehiscencia de esternotomía, sin signos de complicación actual. Circulación colateral y cambios edematosos en partes blandas del tórax y región cervical. Resto del estudio sin nuevos hallazgos.